Tomografía computada de tórax

Hallazgos. Árbol traqueo-bronquial principal permeable. Leve dilatación bronquial cilíndrica bilateral. Leve enfisema pulmonar paraseptal y de trazas de enfisema centrolobulillar. Atelectasias lineales bibasales. No se identifica nódulos pulmonares sospechosos. Superficies pleurales y pericardio sin alteraciones. Corazón de tamaño normal. Grandes vasos mediastínicos de calibre y trayecto normales. Ateromatosis aortocoronaria y de vasos supraaórticos. No se observa linfonodos mediastínicos aumentado de tamaño. Esqueleto torácico sin lesiones traumáticas ni destructivas. Cambios degenerativos de columna dorsal. Pequeña hernia de Bochdalek lateral con contenido adiposo.

Impresión:
Enfisema pulmonar leve. Algunas bronquiectasias bilaterales. Ateromatosis aortocoronaria.